Informe de TC de tórax

Hallazgos:
Examen técnicamente adecuado, con buena opacificación de la arteria pulmonar y sus ramas. Defectos de llene hipodensos en ramas para el segmento basal posterior del lóbulo inferior derecho y en rama subsegmentaria para el lóbulo medio, compatibles con trombos agudos. Tronco de la arteria pulmonar de 31 mm de diámetro. Cámaras cardiacas de tamaño conservado, con relación VD/VI < 1. No se observa derrame pericárdico. Restantes grandes vasos mediastínicos de trayecto y calibre habitual. Ateromatosis calcificada de vasos supraaórticos y aorta. Catéter venoso yugular derecho con extremo distal en vena cava superior. No se observan linfonodos mediastínicos aumentados de tamaño. Superficies pleurales sin alteraciones. Árbol traqueo-bronquial principal permeable. Tubo traqueal con extremo distal a 32 mm de la carina. Leve cantidad de secreciones en tráquea inferior y bronquio derecho. Enfisema pulmonar centrilobular bilateral confluente. Múltiples pequeños focos de condensación en los segmentos superiores y basales de ambos lóbulos inferiores, con mayor compromiso a izquierda, la mayoría de ellos con una distribución centrilobular. Otros pequeños focos en el segmento posterior del lóbulo superior derecho Esqueleto torácico sin lesiones de aspecto agresivo ni traumáticas recientes. Sonda enteral con extremo distal en el fondo gástrico.

Impresión:
Tromboembolismo pulmonar agudo segmentario y subsegmentario derecho, sin signos de sobrecarga ventricular derecha. Múltiples focos de condensación centrilobular en ambos lóbulos inferiores, mayores a izquierda. Considerar etiología aspirativa. Enfisema pulmonar bilateral. Dilatación del tronco de la arteria pulmonar. Ateromatosis aórtica y de vasos supraaórticos.